TOMOGRAFÍA COMPUTADA DE TÓRAX

DESCRIPCIÓN DE HALLAZGOS:
Árbol traqueo-bronquial principal permeable. Pulmones adecuadamente insuflados, sin imágenes de condensación. En ambos pulmones se observan pequeños nódulos, a derecha el mayor de ellos en el segmento posterior del LSI de 6 mm y a izquierda dos nódulos en el basal lateral de 4 mm. Los otros nódulos tienen 3 mm o menos y dos de los cuales a derecha impresionan corresponder a linfonodos cisurales. Superficies pleurales y pericardio sin alteraciones. Corazón de tamaño normal. Aneurisma del septum interauricular. Grandes vasos mediastínicos de trayecto y calibre normales. Linfonodos mediastínicos de tamaño normal. Esqueleto torácico sin lesiones.

IMPRESIÓN:
Pequeños nódulos pulmonares de naturaleza indeterminada. Aneurisma del septum interauricular.